Tomografía computada de tórax

Hallazgos:
Adecuado contraste de la arteria pulmonar y sus ramas, dilatación y defectos de llenado centrales en ramas para los segmentos lateral del lóbulo medio, basal lateral y basal posterior en del lóbulo inferior derecho, con extensión a ramas subsegmentarias y de ramas subsegmentarias basales del lóbulo inferior izquierdo, compatible con trombos. El tronco de la arteria pulmonar mide 25 mm. Corazón con aumento de tamaño de las cavidades derechas y de la aurícula izquierda. No se observa derrame pericárdico. Calcificaciones en arterias coronarias. Aorta de calibre normal, con placas de ateroma calcificadas y no calcificadas parietales. Pequeña hernia hiatal por deslizamiento. No se observa derrame pleural ni adenopatías. Vía aérea principal permeable. Leve dilatación bronquial cilíndrica bilateral y algunas bronquiectasias aisladas en el segmento apical del lóbulo superior derecho y medial del lóbulo medio. No se observa focos de condensación ni nódulos pulmonares de catéter sospechoso. Nódulo calcificado en el segmento superior del lóbulo inferior derecho, benigno. Bandas atelectásicas en el lóbulo inferior izquierdo. Patrón de atenuación en mosaico pulmonar bilateral, con menor calibre de los vasos en las áreas hipodensas. Trazas de enfisema pulmonar centrolobulillar. Acuñamiento del cuerpo vertebral T11.

Impresión:
Tromboembolismo pulmonar bilateral de aspecto agudo, con algunos signos tomográficos que pueden reflejar sobrecarga ventricular derecha. Ateromatosis aortocoronaria. Bronquiectasias aisladas bilaterales. Mosaico de perfusión pulmonar bilateral que puede estar dado por enfermedad de la vía aérea pequeña o vascular. Hernia hiatal. Acuñamiento vertebral dorsal bajo.